TC de tórax
Hallazgos: Vía aérea principal permeable. No se observa focos de condensación. Opacidades reticulares asociadas a bronquiolectasias por tracción, de predominio basal y periférico. No se observa panalización. Al comparar con examen previo, ha aumentado el componente fibrótico dado por bronquiolectasias pero no hay variaciones significativas en cuanto a su extensión. Nódulo poligonal de 5 mm adyacente a la cisura mayor derecha, con aspecto de linfonodo intrapulmonar. No se observa derrame pleural ni neumotórax. Grandes vasos mediastínicos de trayecto y calibre conservados. No se observa linfonodos mediastínicos aumentados de tamaño. Corazón de tamaño conservado. En el mediastino anterior se identifica abundante tejido tímico. Esófago aumentado de calibre y contenido alimentario de retención.
Impresión: Signos de enfermedad pulmonar difusa con discreta progresión de los elementos de fibrosis pero estable en cuanto a extensión. Por la ausencia de panal, posiblemente corresponda a NSIP fibrosa. Probable hiperplasia tímica. Dilatación y contenido de retención esofágico, en contexto de esclerodermia.